Tomografía computada de tórax

Hallazgos:
Árbol traqueo-bronquial principal permeable. No se observan imágenes de condensación ni nódulos sospechosos. Superficies pleurales y pericardio sin alteraciones. Corazón aumentado de tamaño a expensas de cavidades izquierdas. Cambios postquirúrgicos de revascularización miocárdica y aparente adelgazamiento del miocardio en la región antero septal media y apical. Grandes vasos mediastínicos de calibre y trayecto conservado. Calcificaciones parietales del arco aórtico y troncos vasculares supraaórticos, estos últimos elongados. No se observan adenopatías mediastínicas. Pequeños nódulos tiroideos derechos. Cambios degenerativos en columna dorsolumbar. No se observan lesiones infiltrativas óseas evidentes en esqueleto torácico. Lesión lítica en el aspecto posterior del cuerpo vertebral de L2, parcialmente evaluable en este estudio. Suturas de esternotomía continuas. Múltiples quistes hepáticos ya conocidos, algunos de menor tamaño respecto a estudio previo. Divertículos colónicos.

Impresión:
Cardiomegalia, con dilatación de cavidades izquierdas. Cambios postquirúrgicos de revascularización miocárdica, con adelgazamiento miocárdico en territorio de la DA, que puede estar en contexto secuela de infarto antiguo. Ateromatosis aórtica y de vasos supraaórticos. Pequeños nódulos tiroideos. Lesión lítica de naturaleza indeterminada en cuerpo vertebral lumbar, parcialmente evaluable en este estudio.